Informe de TC de tórax
Hallazgos: Adecuado contraste de arteria pulmonar y ramas principales. No se observa defecto de llene sugerentes de trombos. El tronco de la arteria pulmonar mide 19 mm. Corazón de tamaño conservado, con una relación ventrículo derecho - ventrículo izquierdo menor a 1. Leve derrame pericárdico. Aorta permeable y de calibre normal. Leve elongación de los troncos supraaórticos. Linfonodos mediastínicos menores de 10 mm. Vía aérea central permeable. Pulmones poco insuflados. Focos de condensación de lóbulos inferiores. Moderado derrame pleural bilateral. Enfisema subcutáneo de la pared toracoabdominal. Nódulo hipodenso tiroideo izquierdo de aproximadamente 7 mm. Moderado hidroneumoperitoneo. Hernia hiatal por deslizamiento. Reservorio de quimioterapia en hemitórax derecho, con catéter subclavio derecho con extremo sobreproyectado en vena cava superior. Catéter venoso yugular izquierdo con extremo en tronco venoso braquiocefálico izquierdo.
Impresión: Examen sin evidencias de tromboembolismo pulmonar. Focos de condensación bibasales. Moderado derrame pleural bilateral. Hidroneumoperitoneo. Enfisema subcutáneo de la pared toracoabdominal. Nódulo tiroideo izquierdo. Hernia hiatal por deslizamiento.